TC de tórax

Hallazgos:
Se logra adecuado contraste a nivel de arteria pulmonar y ramas segmentarias. Artefacto de movimiento respiratorio. No se observa defectos de llene sugerentes de trombos. Arteria pulmonar a nivel de la bifurcación de calibre normal, mide 25 mm. Cámaras cardiacas de tamaño normal, sin desviación de septo y con relación VD/VI menor a 1. Calcificaciones coronarias. Tráquea y bronquios principales permeables. Focos de condensación que comprometen casi la totalidad del lóbulo inferior derecho y segmentos basales del lóbulo inferior izquierdo. También hay focos de relleno alveolar en el segmento posterior del lóbulo superior derecho. No se observa nódulos sospechosos. No se observa derrame pleural. Grandes vasos mediastínicos de trayecto y calibre normal. Calcificaciones en el arco aórtico y aorta descendente. Adenopatías hiliares bilaterales, a derecha con calcificaciones. No se observa lesiones infiltrativas óseas. Catéter yugular derecho con extremo en vena cava superior. Sonda enteral avanzada hasta estómago.

Impresión:
Examen negativo para tromboembolismo pulmonar. Condensación neumónica de lóbulos inferiores y segmento posterior del lóbulo superior derecho. ateromatosis aortocoronaria.